Tomografía computada de tórax

Hallazgos:
En la región subcarinal y rodeando al bronquio fuente derecho, se observa un tejido hipodenso mal definido, que también contacta el margen posterior de la arteria pulmonar derecha y la pared anterior del esófago, sin existir un plano de clivaje con estas estructuras. Se asocia a engrosamiento de las paredes del bronquio fuente derecho y a una adenopatía hiliar derecha de 10 mm, hipercaptante. No se observa otros linfonodos aumentados de tamaño. El esofago presenta un engrosamiento parietal difuso, de aspecto edematoso. No se identifica colecciones periesofágicas ni neumomediastino. Superficies pleurales y pericardio sin alteraciones. Corazón de tamaño normal. Grandes vasos mediastínicos de trayecto y calibre normales. Árbol traqueo-bronquial principal permeable. Pulmones adecuadamente insuflados. Focos de relleno alveolar y opacidades centrolobulillares en el segmento superior del lóbulo inferior derecho. Bandas atelectásicas subsegmentarias en ambos lóbulos inferiores. Nodulo de 3 mm en la periferia del segmento basal posterior del lóbulo inferior derecho, indeterminado. Esqueleto torácico sin lesiones traumáticas ni infiltrativas evidentes.

Impresión diagnóstica:
Focos de relleno alveolar y opacidades centrolobulillares en el segmento superior del lóbulo inferior derecho, asociados a una adenopatía hiliar derecha y la presencia de un tejido en el mediastino medio que envuelve el bronquio fuente derecho y la carina, y contacta la arteria pulmonar y el esófago ¿infiltrativo?. Indispensable comparar con estudios previos no disponibles al momento de este informe. Leve engrosamiento de las paredes del bronquio fuente derecho. Engrosamiento difuso de las paredes del esófago en todos sus segmentos, de aspecto edematoso.